TC de tórax
Hallazgos: Árbol traqueo-bronquial principal permeable. Pulmones adecuadamente insuflados, sin imágenes de condensación ni nódulos sospechosos. Pericardio sin alteraciones. Derrame pleural laminar a derecha. Corazón de tamaño normal. Grandes vasos mediastínicos de trayecto y calibre normales. No se observan linfonodos mediastínicos aumentados de tamaño. Esqueleto torácico sin lesiones traumáticas ni infiltrativas evidentes. Nódulo tiroideo del itsmo y lóbulo derecho de 20 mm.
Impresión diagnóstica: Nódulo tiroideo. Leve derrame pleural derecho.